TOMOGRAFÍA COMPUTADA DE TÓRAX

HALLAZGOS:
Examen técnicamente adecuado, con buena opacificación de la arteria pulmonar y sus ramas. Se observan algunos defectos de llene en las ramas de la arteria pulmonar para el lóbulo inferior derecho, para el segmento apical del lóbulo superior derecho y para el segmento ápico-posterior izquierdo. Tronco de arteria pulmonar de 26 mm de diámetro. Cámaras cardíacas de tamaño conservado, con relación VD/VI menor a 1. Ateromatosis coronaria. Grandes vasos mediastínicos sin alteraciones. Ateromatosis del arco aórtico y algunos vasos supraaórticos. Árbol traqueo-bronquial principal permeable. Tubo traqueal a 32 mm de la carina Persisten extensas opacidades parenquimatosas en vidrio esmerilado, difusas y bilaterales, con aumento de los focos de atelectasia/condensación en los aspectos posteriores tanto de los lóbulos superiores como inferiores. Enfisema paraseptal leve. No se observa derrame pleural. Adenopatías paratraqueal inferior izquierda y subcarinales, indeterminadas. No se observan lesiones destructivas en el esqueleto torácico. Barras y tornillos de fijación en la columna torácica y lumbar. Sonda enteral en esófago torácico con extremo distal del antro gástrico.

IMPRESIÓN:
Signos de tromboembolismo pulmonar agudo lobar derecho y segmentario bilateral, sin signos de sobrecarga ventricular derecha. Extensas opacidades en vidrio esmerilado difusas, bilaterales con atelectasia/condensaciones de los segmentos posteriores de ambos lóbulos superiores e inferiores, compatible con neumonía COVID 19. Enfisema paraseptal leve. Resto del examen sin cambios significativos.